DESCRIPCIÓN DE HALLAZGOS: Tiroides marcadamente aumentada de tamaño de manera difusa, en la región superior cervical con predominio en el lóbulo derecho y en la región inferior con extensión intratorácica de predominio en el lóbulo izquierdo. Su estructura heterogénea de aspecto nodular bilateral con calcificaciones gruesas Tiene límites bien definidos y gran efecto de masa sobre tráquea y esófago, a los cuales desplaza ,sin signos de invasión secundaria de tejidos adyacentes. Istmo tiroideo mide 29 mm de diámetro, presenta lesión nodular de 27 x 36 mm. Lóbulo derecho mide 5,6 x 4,7 en sus diámetros antero posterior, transverso. El lóbulo izquierdo, con extenso crecimiento cefalocaudal, con extremo distal a la altura del arco aórtico. Mide 6,3 x 4,2 en los mismos ejes. Tráquea con trayecto de orientación lateral derecho. El lumen de la tráquea se observa significativamente disminuido calibre, en más de 70%. Bronquios principales permeables.. Grandes vasos mediastínicos de trayecto y calibre normal. Pulmones sin imágenes de condensación ni nódulos de aspecto sospechoso. No se observa derrame pleural. No se observa linfonodos mediastínicos aumentados de tamaño. Corazón de tamaño normal. No se observa derrame pericardio. Esqueleto torácico sin lesiones óseas traumáticas ni destructivas.
IMPRESIÓN: Gran bocio multinodular con extensión intratorácica en el lado izquierdo. Significativa estenosis traqueal secundaria.